Tomografía computada de tórax

Descripción de hallazgos:
Vía aérea principal permeable. Pulmones sin focos de condensación ni nódulos sospechosos. No se observa derrame pleural ni neumotórax. Corazón de tamaño normal. Bolsillo de derrame pericárdico anterior, de hasta 12 mm de espesor. Grandes vasos mediastínicos de calibre y trayectos conservados. Placas de ateroma calcificadas en el botón aórtico. No se observan adenopatías mediastínicas. Esqueleto óseo sin lesiones destructivas. Destacan prominentes osteofítos anterolaterales en vértebras dorsales medias.

Impresión:
Examen sin evidencia de diseminación intratorácica de su patología de base. Leve derrame pericárdico anterior. Ateromatosis aórtica.